Descripción de hallazgos:
Examen técnicamente adecuado, con buena opacificación de la arteria pulmonar y sus ramas principales. Pequeño defecto de llene central de una rama segmentaria basal izquierda, compatible con trombo agudo. El tronco de la arteria pulmonar mide 33 mm de diámetro. Cámaras cardíacas de tamaño conservado, con relación VD/VI <1. Pericardio sin alteraciones. Árbol traqueobronquial principal permeable, con algunas secreciones en la pared posterior traqueal. Disminución del volumen pulmonar. Extenso retículo y vidrio esmerilado, asociado a bronquiectasias y bronquiolectasias por tracción, con compromiso periférico y peri bronco vascular, de predominio bibasal, con evidencia de panalización, que presenta progresión respecto al estudio previo, principalmente en el lóbulo medio y e inferior derechos. Nódulo sólido de la base pulmonar derecha descrita previamente ya no es evidente, dado la progresión enfermedad. No se observa derrame pleural, Algunos linfonodos aumentados de tamaño, sin cambios significativos. Esófago aumentado de calibre. Estructura ósea sin lesiones de aspecto agresivo.

Impresión:
Tromboembolismo pulmonar agudo segmentario izquierdo, sin signos de sobrecarga ventricular derecha. Enfermedad pulmonar intersticial fibrosante, que ha progresado respecto estudio previo. Dilatación del tronco arteria pulmonar, como signo de hipertensión pulmonar. Esófago dilatado.